TOMOGRAFÍA COMPUTADA DE TÓRAX
HALLAZGOS: Se ha resuelto el derrame pleural izquierdo. Moderado derrame pleural derecho, con leve engrosamiento y realce difuso de la pleura y algunas burbujas de gas en su interior. Drenaje multipropósito en el receso costofrénico posterior derecho. Corazón y vasos del mediastino sin cambios. No han aparecido adenopatías mediastínicas. Pequeña adenopatía de 5 mm diafragmática anterior derecha. Los trombos basales derechos
IMPRESIÓN: Bandas atelectásicas en lóbulo medio, língula y lóbulo inferior izquierdo. Atelectasia parcial de los segmentos basales del lóbulo inferior derecho. Resto del examen sin nuevos hallazgos relevantes que consignar.